Informe de TC de tórax
Descripción de hallazgos: Cuerpo extraño alargado en el lumen del segmento proximal del bronquio fuente izquierdo, que no se moviliza con la tos. No se identifica neumomediastino ni colecciones mediastínicas Parénquima pulmonar sin imágenes de condensación. Atelectasia parcial del segmento apicoposterior del lóbulo superior izquierdo y bandas atelectásicas en el segmento apical del lóbulo superior derecho. Estas se acompañan de algunos nódulos pulmonares calcificados bilaterales, el mayor en el segmento apicoposterior del lóbulo superior izquierdo de aproximadamente 18 mm con calcificaciones heterogéneas y redondeadas. No se aprecia derrame pleural. Corazón de tamaño normal. Pericardio sin alteraciones. Calcificaciones coronarias. Grandes vasos mediastínicos de trayecto y calibre normales. Algunas placas calcificadas en aorta descendente. No se observa linfonodos mediastínicos aumentados de tamaño. Calcificaciones en linfonodos hiliares bilaterales y mediastínicos. No se aprecia lesiones óseas traumáticas ni destructivas. Hernia diafragmática posterior izquierda con contenido adiposo.
Impresión diagnóstica: Cuerpo extraño endobronquial izquierdo. Cambios de aspecto secuelar en lóbulos superiores. Ateromatosis aortocoronaria.